HALLAZGOS:
Examen técnicamente adecuado, con buena opacificación de la arteria pulmonar y sus ramas. No se observan defectos de llene en el árbol arterial pulmonar compatibles con trombos. Tronco de la arteria pulmonar de 26 mm de diámetro. Cámaras cardiacas de tamaño conservado, con relación VD/VI < 1. Ateromatosis cálcica de arterías coronarias Grandes vasos mediastínicos sin alteraciones. Ateromatosis cálcica en aorta descendente y vasos supraorticos Catéter venoso yugular derecho con extremo distal en vena cava superior No se observan linfonodos mediastínicos aumentados de tamaño. Derrame pleural bilateral de moderada cuantía asociado atelectasia pasivas de ambos lóbulos inferiores y segmentos posteriores de lóbulos superiores. Superficies del pericardio sin alteraciones. Tubo endotraqueal a 35.9 mm de la Carina. No se identifican imágenes de condensación ni neumotórax. Pequeño nódulo pulmonar solido de 3mm en el LSD (imagen 99) Esqueleto torácico sin lesiones traumáticas ni infiltrativas evidentes .Espondilosis dorsal multisegmetarias Sonda enteral con extremo distal en estomago.

IMPRESIÓN:
Examen sin evidencias de tromboembolismo pulmonar. Moderado derrame pleural bilateral asociado atelectasia pasivas Nódulo pulmonar en el LSD de naturaleza indeterminada Ateromatosis coronaria, de vasos supraaórticos y aorta descendente